TC de tórax

Descripción de hallazgos:
Aorta torácica permeable y de calibre conservado, sin imágenes parietales espontáneamente hiperdensas ni flap de disección. Origen de los troncos supraaórticos permeables. Algunas placas de ateroma calcificadas parietales aórticas y en arteria subclavia izquierda. No se observa defecto de lleno en ramas arteriales pulmonares principales sugerentes de trombos. Corazón de tamaño conservado. Calcificaciones en arterias coronarias. No se observan colecciones mediastínicas. Tubo endotraqueal monobronquial derecho. Catéter venoso yugular derecho con extremo en tronco venoso braquiocefálico derecho. El resto del estudio no muestra variaciones significativas. Condensación y atelectasia del lóbulo inferior izquierdo. Ha disminuido el relleno alveolar del lóbulo inferior derecho. Persiste moderado derrame pleural izquierdo sin variaciones.

Impresión diagnóstica:
Ateromatosis cálcica aórtica, de arteria subclavia izquierda y de arterias coronarias. Condensación y atelectasia del lóbulo inferior izquierdo. Moderado derrame pleural izquierdo. Intubación monobronquial derecha.